Informe de TC de tórax

Descripción de hallazgos:
Tráquea y bronquios principales permeables, de calibre normal. Persisten las escasos focos de fibrosis cortical en los lóbulos inferiores y lóbulo medio, caracterizados por reticulo intralobulillar y bronquiolectasias por tracción, sin panalización. No se observa derrame pleural. Nódulo de 5 mm de diámetro completamente calcificado, en el segmento apical del LSI en el interior de una pequeña formación quística, posiblemente un bronquio subsegmentario dilatado. En retrospectiva dicho nodulo ya estaba presente en examenes previos y no presenta cambios. Grandes vasos mediastinicos de trayecto y calibre normal. Placas calcificadas en las paredes aórticas. Corazón de tamaño normal. Calcificaciones aislada en arteria coronaria DA. Linfonodo paraaórtico calcificado. Esqueleto torácico sin alteraciones.

Impresión diagnóstica:
Escasos elementos de fibrosis cortical de caracter inespecifico, sin variaciones. Ateromatosis calcica aortica y coronaria. Pequeño nodulo calcificado en el LSI aparentemente endobronquial.